TC de tórax

Descripción de hallazgos:
Examen limitado por artefacto de movimiento respiratorio, que disminuye la calidad de imagen. Vía aérea principal permeable, con secreciones en el lumen de la tráquea proximal. Leve enfisema pulmonar paraseptal y pequeños quistes aéreos en los lóbulos inferiores. No se identifica nódulos pulmonares de carácter sospechoso. Nódulos completamente calcificados en el pulmón derecho, benignos. Opacidades en vidrio esmerilado periféricas en los lóbulos inferiores. No se observa derrame pleural. Grandes vasos mediastínicos de calibre conservado. Placas de ateroma calcificadas parietales aórticas y en troncos supraaórticos; elongación y tortuosidad del tronco arterial braquiocefálico derecho, lo que se corresponde con el ensanchamiento mediastínico superior derecho descrito en radiografía previa. Corazón de tamaño normal, sin derrame pericárdico. Calcificaciones en arterias coronarias. Pequeña hernia hiatal por deslizamiento. No se observaron adenopatías. Linfonodos mediastínicos derechos calcificados. Dilatación de la vía biliar intra y extrahepática, extremo de catéter en el lumen del colédoco. Gran lesión hipodensa pancreática de 82 mm y un cálculo calcificado en el colédoco distal. Nódulos renales izquierdos. Nódulo parcialmente calcificado en el plano dermo-epidérmico del epigastrio, de 7 mm.

Impresión:
Vidrio esmerilado bibasal, puede ser de origen inflamatorio o hipoventilatorio. Ateromatosis aortocoronaria. Enfisema pulmonar.